Hallazgos: Árbol traqueo-bronquial principal permeable. Leve engrosamiento bronquial difuso. Enfisema centrolobulillar confluente y paraseptal leve de predominio en lóbulos superiores. Áreas parchadas de vidrio esmerilado con distribución periférica y peribronvascular en lóbulos superiores y medio, en este último de mayor extensión, con algunos focos de condensación también peribroncovasculares. No se observa nódulos. Superficies pleurales y pericardio sin alteraciones Corazón de tamaño normal. Grandes vasos mediastínicos de calibre y trayecto normales. Ateromatosis aórtica y de vasos supraaórticos. Linfonodos cervicales izquierdos aumentados de tamaño, el mayor mide 18 mm en su eje mayor. Linfonodos de 6 y 8 mm de eje menor hiliar derecho, prevertebrales y periaórticos derechos en el grupo del ligamento pulmonar respectivamente. Fractura de la plataforma superior del cuerpo vertebral de L3, sin compromiso del muro posterior. Secuelas de fracturas costales bilaterales.
Impresión diagnóstica: Focos de condensación y vidrio esmerilado bilaterales, que pueden ser de origen infeccioso. Enfisema pulmonar. Adenopatías cervicales anteriores izquierdas, hiliares y mediastínicas derechas. Ateromatosis aortica y de vasos supraaórticos. Fractura de L3.